Tomografía computada de tórax
Hallazgos: Tráquea y bronquios: permeables sin alteraciones. Parénquima: no se observan focos de condensación. Pequeño nódulo sólido calcificado de 3 mm, de aspecto benigno y otro nódulo en vidrio esmerilado de 8 mm en el en el segmento ápico-posterior del lóbulo superior izquierdo. Pleura: no se observa derrame pleural. Vasos mediastínicos: de trayecto y calibre normal. El tronco de la arteria pulmonar mide 25 mm. Corazón y pericardio: sin alteraciones. Esófago: normal. Linfonodos mediastínicos: no se observan linfonodos aumentados de tamaño. Estructura ósea: nódulos de Schmorl en cuerpos vertebrales torácicos. Pared torácica: sin alteraciones.
Impresión: Nódulo pulmonar en vidrio esmerilado en el LSI, probablemente de naturaleza inflamatoria. Resto de examen sin hallazgos patológicos significativos.